TC de tórax

Hallazgos:
Tronco de la arteria pulmonar adecuadamente contrastado y permeable, mide aprox. 28 mm. No se observan defectos de llene sugerentes de trombos en ramas principales ni segmentarias. Corazón aumentado de tamaño, sin imágenes sugerentes de trombos intracavitarios. Árbol tráqueo-bronquial principal permeable. Grandes vasos mediastínicos de trayecto y calibre normal. Importante ascenso del hemidiafragma derecho, ¿parálisis frénica?. Foco de condensación en los segmentos basales del lóbulo inferior derecho asociado a leve derrame pleural. Engrosamiento del intersticio peribroncovascular del lóbulo inferior izquierdo. Pequeñas áreas de atenuación en vidrio esmerilado en el lóbulo superior derecho, de aspecto inespecífico. Finas bandas atelectásicas en ambos lóbulos superiores. No se observa linfonodos mediastínicos aumentados de tamaño. Ateromatosis cálcica de la aorta.

Impresión:
Examen negativo para TEP: Condensación del lóbulo inferior derecho asociada a derrame pleural leve. Ateromatosis aórtica.